HALLAZGOS: Árbol traqueo-bronquial principal permeable. Tubo endotraqueal a 17 mm de la carina. A nivel del bronquio fuente izquierdo se observa contenido denso parcialmente obstructivo, que conforma un nivel. Extenso y severo enfisema panancinar bilateral, que compromete la totalidad del parénquima pulmonar. Se observan múltiples bulas que comprometen ambos campos pulmonares, la mayor de ellas hacia el polo superior del pulmón izquierdo mide 50 x 53 x 97 mm. Además se observa relleno alvoelar y broncograma aéreo comprometiendo todo el lóbulo inferior izquierdo. Impresiona tener un componente necrótico coleccionado hacia el segmento superior del lóbulo inferior izquierdo. Se observa realce pleural adyacente al foco antes descrito. Corazón de tamaño normal. Grandes vasos mediastínicos de trayecto y calibre normales. La aorta ascendete mide 29 mm y el tronco de la arteria pulmonar mide 24 mm. Adenopatías mediastínicas paratraqueales izquierda y subaórticas, la mayor de ellas mide 12 mm. Catéter venosos yugular derecho con extremo distal en vena cava superior. Esqueleto torácico sin lesiones traumáticas ni infiltrativas evidentes.
IMPRESIÓN: Neumonía basal izquierda, con algunos signos de necrosis intrapulmonar, colecciones del segmento superior del lóbulo inferior izquierdo y pleuritis reactiva-inflamatoria adyacente. Adenopatías mediastínicas. Extenso enfisema panlobulillar.